Hallazgos:
Examen con artefactos de movimiento Árbol tráqueo-bronquial principal permeable. Grandes vasos mediastínicos de trayecto y calibre normal. Opacidades bibasales posteriores que pudieran corresponder a fenómenos hipoventilatorios por expiración. No se identifican condensaciones. Nódulo subpleural de 5 mm en segmento inferior del LII. No se observa derrame pleural. No se observa linfonodos mediastínicos aumentados de tamaño. Corazón de tamaño normal. Ateromatosis aortica y de arterias coronarias.

Impresión diagnóstica:
Fenómenos hipoventilatorios bibasales por espiración. No hay evidencias de TBC milliar. Ateromatosis aortica y de arterias coronarias.